Tomografía computada de tórax
Hallazgos: Árbol tráqueo-bronquial principal permeable. Discreto derrame pleural derecho asociado a atelectasia de los segmentos basales. Parénquima pulmonar sin imágenes de condensación. Bandas atelectásicas subsegmentarias en el lóbulo medio y lóbulos inferiores. Pequeño nódulo calcificado de 2 mm en el segmento ápico-posterior del lóbulo inferior izquierdo, benigno. Leve engrosamiento septal en la región basal de ambos pulmones, algo mayor a derecha. Corazón de tamaño normal. No se observa derrame pericárdico. Grandes vasos mediastínicos de trayecto y calibre normales. No se observan linfonodos mediastínicos aumentados de tamaño. Reservorio pectoral subcutáneo derecho con un catéter con extremo en vena cava superior. Leves cambios degenerativos multisegmentarios de la columna dorsal.
Impresión diagnóstica: Examen sin evidencias de diseminación intratorácica de primario conocido. Leve derrame pleural derecho.